Tomografía computada de tórax

Hallazgos:
Adecuado contraste de la arteria pulmonar y sus ramas principales, no se observa defectos de llene sugerentes de trombos. Tronco arterial pulmonar de calibre normal, aunque las ramas principales están dilatadas. Corazón de tamaño normal, no se observa derrame pericárdico. Calcificación del anillo mitral y las arterias coronarias. Aorta de calibre normal, tortuosa, con placas de ateroma parietales. Colaterales venosas en el mediastino y pared torácica, concordante con trombosis de vasos del cuello, descrita en exámenes previos. No se observaron adenopatías ni derrame pleural. Vía aérea principal permeable. Dilatación bronquial cilíndrica bibasal. Atelectasia crónica parcial del segmento basal posterior del lóbulo izquierdo. Nódulo calcificado paracidural izquierdo, benigno. No se observa nódulos de morfología sospechosa. Patrón de atenuación en mosaico pulmonar bilateral, con vidrio esmerilado parcheado y áreas hipodensas con menor calibre de los vasos, también descrito en exámenes previos. Secuela de fracturas costales bilaterales y del esternón. Cambios degenerativos glenohumerales acentuados, mayores a izquierda. Acuñamientos vertebrales dorsales y lumbares múltiples con leve pérdida del normal alineamiento del muro posterior vertebral. Dilatación de la vía biliar.

Impresión:
Sin evidencias de tromboembolismo pulmonar. Bronquiectasias bilaterales y signos de enfermedad de la vía aérea. Ateromatosis aortocoronaria.